TC DE TÓRAX
DESCRIPCIÓN DE HALLAZGOS: Árbol tráqueo-bronquial principal permeable. No se observa imágenes de condensación. No se identifica nódulos sospechosos. Retículo intralobulillar subpleural en ambas bases y segmento lingular inferior. Escasas bronquiolectasias por tracción hacia las bases. No se observa panal. Corazón de tamaño normal. No se observa derrame pericárdico. Superficies pleurales sin alteraciones. No se observa derrame. Grandes vasos mediastínicos de trayecto y calibre normal. El tronco de la arteria pulmonar mide 25 mm. Linfonodos paratraqueales derechos, subcarinales, subaórticos y perivasculares, de hasta 7 mm de eje menor. Linfonodos axilares bilaterales de hasta 9 mm. No se observa lesiones óseas traumáticas ni destructivas en esqueleto torácico.
IMPRESIÓN: Enfermedad pulmonar difusa leve, con elementos de fibrosis, que puede estar en contexto de patología de base.